DESCRIPCIÓN DE HALLAZGOS:
Examen limitado por artefacto de movimiento respiratorio en las bases. Árbol traqueo-bronquial principal permeable. Tenues opacidades en vidrio esmerilado en ambos lóbulos inferiores, de aspecto hipoventilatorio. Opacidad periférica en vidrio esmerilado mal delimitada en el segmento posterior del lóbulo superior derecho. Pequeño nódulo pulmonar subsólido de 3 mm de diámetro (imagen 148) en el segmento anterior del lóbulo superior derecho, de aspecto inespecífico. Bandas atelectásicas bibasales. Derrame pleural laminar bilateral. Pericardio sin alteraciones. Corazón de tamaño conservado. Prótesis biologica valvular aórtica. Signos de cirugía de revascularización miocárdica. Calcificaciones coronarias. Grandes vasos mediastínicos de trayecto y calibre normales. Ateromatosis aórtica y en troncos supraaórticos. Adenopatías para-aorticas, subcarinales e hiliares bilaterales de hasta 14 mm de diámetro. Imagen nodular de 15 mm en cadena interna izquierda, sugerente de adenopatía. Esqueleto torácico sin evidencia de lesiones agresivas. Alambres de esternotomía continuos.

IMPRESIÓN:
Foco neumónico en el lóbulo superior derecho, opacidades hipoventilatorias en ambos lóbulos inferiores. Poliadenopatías, sospechosas de enfemedad neoplasica. Ateromatosis aortica, coronaria y en troncos supra-aorticos.